TOMOGRAFÍA COMPUTADA DE TÓRAX

HALLAZGOS:
Ocupando los segmentos basales del lóbulo inferior derecho se confirma la presencia de una masa heterogénea relativamente bien delimitada, que mide 9 cm. Que a través de las cisuras se extiende a la región central del LSD y LM. Contacta ampliamente la pleura mediastínica medial. El parénquima pulmonar muestra un compromiso difuso con patrón de enfisema asociado a fibrosis. No se observan nódulos pulmonares a distancia. Adenopatía mediastínica parcialmente calcificada, de1 cm en hilio pulmonar izquierdo. Adenopatías de hasta 15 mm en ubicación subcarinal y paratraqueal derecha. Las imágenes de abdomen superior muestran un nódulo suprarrenal izquierdo, de aproximadamente 13 mm. Mínimo derrame pleural derecho adyacente a la masa ya descrita.

IMPRESIÓN DIAGNÓSTICA:
Consistente con neoplasia broncogénica del campo pulmonar derecho. Adenopatías mediastínicas inclusive contralaterales. Nódulo suprarrenal izquierdo de aspecto indeterminado.